Tomografía computada de tórax
Descripción de hallazgos: Arbol tráqueo bronquial permeable. Pequeños traqueoceles en la pared posterior de la traquea proximal y en situación subcarinal. Se observa disminución de volumen de ambos lóbulos inferiores, asociado a imágenes de retículo intralobulillar, bronquiectasias-bronquiolectasias por tracción y panalización, sin cambios significativos respecto a examen previo. Persisten opacidades periféricas en vidrio esmerilado de ambos lóbulos superiores asociadas a bronquiolectasias por tracción. No se observa derrame pleural. Corazón de tamaño normal. Pericardio sin derrame. Dilatación del tronco de la arteria pulmonar hasta 35 mm. El resto de los grandes vasos mediastínicos son de calibre y trayecto conservados. Linfonodos paratraqueales inferiores e hiliar izquierdo, de hasta 11 mm. Dilatación esofágica severa sin cambios respecto a examen previo. Esqueleto óseo torácico sin lesiones destructivas.
Impresión: Estabilidad del compromiso pulmonar difuso fibroso secundario a esclerodermia. Aumento de calibre del tronco de la arteria pulmonar, sin variaciones. Dilatación esofágica, en contexto de su enfermedad de base.